Hallazgos:
Tráquea y bronquios principales permeables. Estructuras vasculares mediastínicas de trayecto y calibre normales. No se observa linfonodos mediastínicos aumentados de tamaño. Corazón de tamaño normal. Pericardio fino. Superficie pleural lisa. Pequeño nódulo sólido inespecífico de 4 m diámetro en el segmento lingular inferior.

Impresión:
Sin hallazgos patológicos significativos.